Antecedentes: Artritis reumatoidea. Obs enfermedad pulmonar difusa versus infecciosa.
Hallazgos: Tráquea y bronquios permeables. Leve engrosamiento paredes bronquiales. Pequeñas dilataciones bronquiales periféricas. En las regiones inferiores se observan imágenes de apariencia quística de distintos tamaños y pared perceptible, algunas redondeadas, otras alargadas, lobuladas o algunas ramificadas, la mayoría de ellas periféricas, que impresionan relacionadas con la vía aérea distal y que pueden corresponder a bronquiolectasias. Tenue vidrio esmerilado peribronquial y opacidades nodulares en los lóbulos inferiores con un nódulo de mayor tamaño en el lóbulo inferior derecho de 8 mm. (Imagen 181). Escasas imágenes de impactación mucosa. En los cortes espiratorios se observa un patrón en mosaico, sin embargo no cumplen criterios estrictos de atrapamiento. Retículo subpleural bilateral de predominio en los lóbulos superiores y leves cambios fibrosos como signos de una enfermedad intertsticial inicial. Superficies pleurales normales. Aorta torácica y arteria pulmonar de calibre conservado. Corazón de tamaño normal. Linfonodos hiliares y mediastínicos sin alteraciones. Estructura ósea sin lesiones destructivas o infiltrativas.
Impresión diagnóstica: Signos de compromiso inflamatorio de la vía aérea. Imágenes quísticas inferiores algunas de las cuales impresionan relacionados con dilatación bronquialar periférica. La apariencia podría plantear el diagnóstico diferencial con una neumonia intersticial linfocítica y una bronquiolitis folicular. Leves cambios fibrosos apicales bilaterales en el contexto de una enfermedad intersticial inicial.